Informe de TC de tórax

Hallazgos:
Tráquea y bronquios principales permeables. Múltiples nódulos pulmonares de bordes espiculados e irregulares, de distintos tamaños y distribución aleatoria, algunos de ellos cavitados y otros marginados por vidrio esmerilado, que van desde 2 a 30 mm. Destaca lesión de centro hipodenso de 38 x 23 mm en segmento basal posterior del LII que estenosa completamente bronquios subsegmentarios y que contacta íntimamente la pleural parietal y mediastínica, presenta áreas de densidad líquida similar al derrame pleural adyacente con dudosa solución de continuidad. Hacia los hilios éstos nódulos coalescen formando condensaciones masiformes que determinan estenosis bronquiales, las que son críticas e incluso completas en bronquios segmentarios posterior, lateral y anteromedial del LID con atelectasia parcial de este lóbulo secundaria, y apicoposterior del LSI. Estenosis significativas también se observan en bronquio lobar del LM y segmentario anterior del LSD. No se observa invasión vascular categórica. No se observan focos de condensación. Leve derrame pleural izquierdo. Corazón de tamaño normal. Pericardio fino. Tronco pulmonar mide 31 mm de diámetro. Aorta torácica de calibre normal. Adenopatía paratraqueal derecha de 11 mm. Cambios postquirúrgicos mamarios izquierdos. Focos escleróticos del arco posterior de la 5ª costilla izquierda y del manubrio esternal.

Impresión:
Múltiples nódulos pulmonares metastásicos que coalescen en condensaciones masiformes perihiliares determinando estenosis bronquiales, según lo descrito. Masa de centro hipodenso basal posterior izquierda con signos sugerentes de fístula pleural. Leve derrame pleural izquierdo. Lesiones escleróticas costal izquierda y esternal sugerentes de implantes secundarios. Pequeña adenopatía paratraqueal derecha. Leve dilatación de la arteria pulmonar.